Hallazgos:
Árbol tráqueo-bronquial principal permeable. Foco de relleno alveolar periférico en el segmento superior del lóbulo inferior izquierdo. Nódulos pulmonares de hasta 2 mm en el LSD y língula (imágenes 259, 262). Múltiples pequeños granulomas calcificados. Pleura sin alteraciones. Corazón de tamaño normal. Pericardio sin alteraciones. Válvula mitral. Calcificaciones coronarias. Aorta torácica de trayecto y calibre conservado. Aumento calibre del tronco de la arteria pulmonar, mide 32 mm. No se observa linfonodos mediastínicos aumentados de tamaño. Esqueleto sin lesiones infiltrativas. Suturas metálicas de esternotomía, con última asa discontinua.

Impresión diagnóstica:
Foco de relleno alveolar en el lóbulo inferior izquierdo, que podría ser de origen inflamatorio - Infeccioso Pequeños nódulos pulmonares derechos, inespecíficos. Aumento calibre del tronco de la arteria pulmonar.